TC de tórax
ANTECEDENTES CLÍNICOS: Ateromatosis carotidea. Doppler reciente que muestra fenómeno de robo vertebral izquierdo. Con el examen se confirma una ateromatosis significativa de la aorta torácica que predomina en el arco y porción descendente, con un predominio de placas no calcificadas de superficie marcadamente irregular. Tronco arterial braquio cefálico derecho es amplio y permeable, si bien tortuoso, no presentando lesiones ateromatosas de significación. Subclavia derecha y vertebral derecha permeables en sus regiones proximales. Arteria carótida izquierda amplia y permeable, tortuosa. La arteria subclavia izquierda presenta marcada ateromatosis en su tercio proximal, y a unos dos centímetros de su origen, una oclusión corta, hacia distal de la cual presenta adecuada opacificación con el medio de contraste. Arteria vertebral izquierda permeable en su región proximal. Subclavia izquierda permeable. Corazón de tamaño normal, no hay alteraciones pericárdicas. Tráquea y bronquios principales permeables. Fenómenos hipoventilatorios en ambas bases pulmonares. Linfonodos calcificados mediastínicos de ubicación subcarinal y en hilio pulmonar derecho. Ateromatosis calcificada coronaria.
Impresión: Oclusión proximal de la subclavia izquierda. Marcada ateromatosis con placas de alto riesgo del arco y la aorta descendente. Ateromatosis coronaria.